Tomografía computada de tórax

Hallazgos:
Vía aérea principal permeable. Derrame pleural laminar bilateral asociado a atelectasia pasiva de los segmentos basales posteriores y laterales. Bandas atelectásicas en ambos lóbulos inferiores. No se identifican focos de condensación. No se observan nódulos. Superficies pleurales de aspecto normal. Grandes vasos mediastínicos de trayecto y calibre normales. No se aprecia derrame pericárdico. Cavidades cardiacas de tamaño normal. Estructura ósea sin alteraciones relevantes.

Impresión diagnóstica:
Leve derrame pleural bilateral laminar asociado a atelectasias pulmonares basales subsegmentarias.